TC DE TÓRAX
DESCRIPCIÓN DE HALLAZGOS: Tráquea y bronquios principales permeables. No se identifica foco de condensación en el parénquima pulmonar. Nódulo de 3 mm. en segmento anterior del LSI. No se observa derrame pleural. Aorta de calibre conservado, sin placas de ateroma calcificadas. No se observan linfonodos mediastínicos mayores de 10 mm. de diámetro. Corazón de tamaño normal. Incidentalmente en la exploración abdominal alta se identifica una lesión hipodensa en la unión de los segmentos II y IV hepático y que mide 10 mm. de diámetro.
IMPRESIÓN: Examen sin alteraciones significativas en el segmento torácico. Lesión focal hepática izquierda, eventualmente evaluar dirigidamente con Tomografía Computada de Abdomen con contraste.